TC de tórax
Hallazgos: Arbol traqueobronquial principal permeable. Se confirma compromiso pulmonar difuso caracterizado por aumento de la densidad en “vidrio esmerilado”, opacidades reticulares, bronquiolectasias por tracción, interfases y líneas irregulares, con cierto predominio de lóbulos superiores, y compromiso tanto central como periférico. Tenues áreas de menor atenuación en ambos lóbulos inferiores, que pueden corresponder a áreas de atrapamiento aéreo. No se observa enfisema significativo, bula de 3,6 cm lingular inferior. Adenopatías mediastínicas aortopulmonares, paratraqueales inferiores y subcarinales. Aorta y arteria pulmonar de calibre normal. Corazón de tamaño normal. No hay derrame pleural ni pericárdico.
Impresión: Enfermedad pulmonar difusa con elementos de fibrosis, por su patrón podría corresponder a neumonitis por hipersensibilidad.